Informe de TC de tórax
Hallazgos: Árbol traqueo-bronquial principal permeable. No se observa imágenes de condensación Nódulo en vidrio esmerilado de 5 mm en el segmento apical del lóbulo superior derecho (imagen 53) y de tamaño que
Impresión: Superficies pleurales y pericardio sin alteraciones. Corazón de tamaño normal. Grandes vasos mediastínicos de trayecto y calibre normales. Mínima ateromatosis de vasos supraaórticos. No se identifican linfonodos mediastínicos aumentados de tamaño. Linfonodo hiliar derecho de 9 mm, sin cambios. Esqueleto torácico sin lesiones traumáticas ni destructivas evidentes. IMRESION TOMOGRAFICA: Pequeño nódulo pulmonar en vidrio esmerilado, indeterminado. Mínima ateromatosis de vasos supraaórticos.